Informe de TC de tórax

Hallazgos:
Árbol traqueo-bronquial principal permeable. Impactación mucosa en el bronquio para el segmento inferior de la língula. No se observa imagen de condensación. Nódulos de 7 mm en el segmento superior de la língula (imagen 150) y de 3 mm en el segmento basal anterior del lóbulo inferior derecho (205) y en segmento anterior del LSD (90). Banda atelectásicas basales derechas. Trazas de enfisema centroacinar. Superficies pleural y pericárdica sin alteraciones. Grandes vasos mediastínicos de calibre trayecto normal. Corazón de tamaño normal. Calcificaciones en arterias coronarias. Adenopatías paratraqueales superiores e inferiores derechas de hasta 17 mm, adenopatías supraclaviculares derecha de 22 mm y al menos tres adenopatías cervicales inferiores derechas de hasta 36 mm en su eje mayor. Adenopatías retrocrurales derechas de hasta 11 mm en su eje corto. Acuñamiento anterior del cuerpo vertebral de L1.

Impresión diagnóstica:
Adenopatías cervicales, supraclaviculares y mediastínicas derechas. Pequeños nódulos pulmonares bilaterales, de naturaleza indeterminada. Ateromatosis coronaria.